Informe de TC de tórax
Hallazgos: Derrame pleural derecho y cambios secundarios a pleurodesis sin variaciones significativas. En el parénquima ha aumentado el compromiso visible con ocupación del espacio aéreo principalmente en el lóbulo medio y lóbulo inferior, engrosamiento difuso de los bronquios en la región hiliar y también ha aumentado el compromiso en el lóbulo superior compatible con linfangitis carcinomatosa, actualmente con mayor número y engrosamiento de septos interlobulillares visibles. En el hemitorórax izquierdo no se observan alteraciones. Han aumentado de tamaño los linfonodos paratraqueal derecho y subcarinal. Ateromatosis aórtica y arterias coronarias. Corazón de tamaño normal. Glándulas suprarrenales normales.
Impresión diagnóstica: Neoplasia pulmonar con evidencias de progresión del compromiso pulmonar visible al comparar con estudio previo. Adenopatías mediastínicas. Derrame pleural sin variación.